TC de tórax
Hallazgos: Árbol tráqueo-bronquial principal permeable. Leve dilatación bronquial bilateral sin engrosamiento parietal, sin cambios significativos con respecto a estudios previos. Remisión completa de las opacidades en vidrio esmerilado basales. No se observa nódulos pulmonares, imágenes de condensación, derrame pleural ni neumotórax. No se identifica linfonodos mediastínicos aumentados de tamaño. Reservorio de quimioterapia sobreproyectado en el músculo pectoral mayor derecho, con el extremo distal del catéter insinuándose en la aurícula derecha. El resto del estudio no presenta nuevos hallazgos que consignar.
Impresión diagnóstica: Control Ca de colon, sin imágenes sugerentes de diseminación intratorácica.